TOMOGRAFÍA COMPUTADA DE TÓRAX
HALLAZGOS: Vía aérea principal permeable. Cambios postquirúrgicos en el ápice pulmonar derecho. Nódulo subsólido paracisural en el segmento lingular de 18 mm, con leve retracción de la pleura adyacente, de similar tamaño. Otro nódulo subsólido con pequeñas imágenes cistoídeas, de 15 mm en el segmento anterior de lóbulo superior izquierdo, también sin variaciones significativas (imagen 103, previo 14 mm). Pequeños nódulos sólidos y subsólidos bilaterales, sin cambios (imagen 91). No se observa derrame pleural. Superficie pleural lisa. Grandes vasos mediastínicos de calibre conservado. Calcificaciones parietales aórticas. Corazón de tamaño conservado. Calcificaciones coronarias. No se observa derrame pericárdico. No se identifica adenopatías mediastínicas. Quiste exofítico y quistes parapiélicos en el riñón derecho. Calcificación puntiforme en el seno renal derecho. Esqueleto torácico sin lesiones infiltrativas.
IMPRESIÓN DIAGNÓSTICA: Nódulos pulmonares sólidos y subsólidos, de predominio izquierdo, estables en tamaño. Ateromatosis aortocoronaria. Quistes renales derechos.